TOMOGRAFÍA COMPUTADA DE TÓRAX
HALLAZGOS: Árbol traqueo-bronquial principal permeable. Condensación pulmonar multifocal con mayor compromiso del lóbulo superior derecho y lóbulo inferior izquierdo. No se observa zonas de excavación. Superficies pleurales y pericardio sin alteraciones. Corazón de tamaño normal. Grandes vasos mediastínicos de trayecto y calibre normales. Adenopatía pretraqueal derecha de hasta 10 mm. Esqueleto torácico sin lesiones.
IMPRESIÓN: Imágenes compatibles con neumonia multifocal.